Informe de TC de tórax

Descripción de hallazgos:
Volúmenes pulmonares conservados. No se observa imágenes de condensación. Se observan nódulos en los siguientes segmentos: · Apico-posterior del LSI: nódulo de 10 mm, de contorno lobulado, con zonas de baja densidad que contacta la pleura. · Posterior del LSD: 6 mm. · Posterior LSD: dos nódulos de 4 y 7 mm de aspecto vascular. · Anterior LID: 8 mm de aspecto vascular · Medial lóbulo medio: 3 mm. · Anteromedial LII: 3 mm · Posterior LID: 6 mm Arbol traqueobronquial de calibre normal, permeable. No hay derrame pleural ni neumotórax. Corazón de tamaño normal, sin derrame pericárdico. Aorta torácica de calibre normal con calcificaciones parietales en el arco aórtico. No se observa adenopatías axilares, hiliares ni mediastínicas.

Impresión:
Nódulo pulmonar en lóbulo superior izquierdo que impresiona corresponder a un hamartoma. Pequeños nódulos pulmonares de naturaleza indeterminada, algunos de ellos impresionan de origen vascular por lo que se sugiere considerar evaluar con uso de contraste EV.